Tomografía computada de tórax
Descripción de hallazgos: Árbol traqueo bronquial principal permeable. Pulmones sin imágenes de condensación. Nódulo en vidrio esmerilado 5 mm en segmento posterior del lóbulo superior derecho (imagen 55). Bandas pleuroparenquimatosas, asociado a algunas bronquiectasias cilíndricas e imágenes nodulares, algunas de ellas calcificadas, de aspecto cicatricial. Superficies pleurales y pericardio sin alteraciones. Corazón de tamaño normal. Grandes vasos mediastínicos de trayecto y calibre normales. No se observa linfonodos mediastínicos aumentados de tamaño. Esqueleto torácico sin lesiones traumáticas ni destructivas. Bocio tiroideo, con múltiples nódulos hipodensos, algunos calcificados.
Impresión: Nódulo sub sólido pulmonar en el lóbulo superior derecho. Se sugiere control en tres meses.